Hallazgos:
Árbol traqueo-bronquial principal permeable. No se identifica focos de condensación ni nódulos sospechosos. Pequeño nódulo completamente calcificado de 2 mm en el lóbulo superior izquierdo, benigno. No se identifica derrame pleural ni pericárdico. Grandes vasos mediastínicos de calibre y trayecto normales. Corazón de tamaño normal. No se identifica adenopatías mediastínicas ni hiliares. Linfonodo calcificado hiliar derecho. El estudio con ventana ósea no muestra lesiones traumáticas ni destructivas torácicas.

Impresión:
Sin hallazgos patológicos.